TOMOGRAFÍA COMPUTADA DE TÓRAX

DESCRIPCIÓN DE HALLAZGOS:
Vía aérea principal permeable. Impactaciones mucosas la vía aérea distal del lóbulo superior derecho. Bandas pleuroparenquimatosas apicales derechas, asociadas a algunos pequeños nódulos calcificados y signos de disminución de volumen, de aspecto secuelar. Atelectasia parcial del lóbulo medio. No se observa focos de condensación ni nódulos de carácter sospechoso. Cisura accesoria del lóbulo inferior derecho. Leve enfisema pulmonar centrolobulillar. No se observa derrame pleural. Bandas atelectásicas basales izquierdas. Grandes vasos del mediastino permeables y de calibre conservado. Placas de ateroma parcialmente calcificadas en aorta descendente, algunas de superficie ulcerada. Corazón de tamaño normal. No se observa derrame pericárdico. No se observa adenopatías. No se observa lesiones óseas destructivas.

IMPRESIÓN DIAGNÓSTICA:
Sin evidencias de diseminación secundaria. Atelectasia parcial del lóbulo medio y cambios secuelares pleuropulmonares apicales derechos. Ateromatosis aórtica. Enfisema pulmonar.